TC de tórax

Descripción de hallazgos:
Corazón de tamaño normal. No se observa derrame pericárdico. No se observan linfonodos mediastínicos aumentados de tamaño. Aorta elongada, con extensa enfermedad ateromatosa parcialmente calcificada en segmento ascendente, arco y descendente, así como en vasos supraaórticos y coronarias. En aorta descendente, posterior al origen de la arteria subclavia izquierda se observa el pseudoaneurisma sacular que se controla, ubicado en el aspecto superolateral del arco. Este se encuentra casi completamente trombosado, mide de 27 x 31 x 33 mm en diámetros cefalocaudal, anteroposterior y transverso, sin cambios significativos. No se observan signos de rotura del pseudoaneurisma, tampoco imágenes de flaps de disección, signos de hematoma ni ulceras penetrantes en el resto del trayecto de la aorta. Los diámetros de la aorta son: Valvular: 21mm. Sinusal:40 mm. Sinotubular: 37 mm. Ascendente proximal:38 mm. Ascendente diámetro máximo:42 mm. Arco: 30 mm. Istmo: 30 mm. Aneurisma diámetro maximo: 57 mm. Aneurisma lumen permeable: 30 mm. Aorta descendente nivel vena pulmonar inferior: 30 mm Via aerea central permeable. No se observan nodulos pulmonares mayor de 3 mm. No se observa derrame pleural ni neumotórax. Artrodesis lumbar parcialmente visualizada.

Impresión:
Extensa enfermedad ateromatosa aortocoronaria. Control de pseudoaneurisma sacular de aorta sin cambios significtaivos respecto a examen previo. Dilatación aneurismática de aorta ascendente.